INFORME DE TC DE TÓRAX

DESCRIPCIÓN DE HALLAZGOS:
Examen técnicamente adecuado, con buena opacificación de la arteria pulmonar y sus ramas. No se observan defectos de llene en el árbol arterial pulmonar compatibles con trombos. Tronco de la arteria pulmonar de 20 mm de diámetro. Cámaras cardiacas de tamaño conservado, con relación VD/VI < 1. Grandes vasos mediastínicos sin alteraciones. No se observan linfonodos mediastínicos aumentados de tamaño. Superficies pleurales y pericardio sin alteraciones. Árbol traqueo-bronquial principal permeable. Opacidades en vidrio esmerilado bibasales que puede estar en contexto de hipoinsuflación. En ubicación donde se observaba el área de infarto pulmonar del segmento basal anteromedial a izquierda, se observa actualmente una atelectasia parcial y focos de condensación periféricos. Además se aprecian focos de consensación pulmonar en los segmento posterior del lóbulo superior derecho y del segmento superior del lóbulo inferior izquierdo. Esqueleto torácico sin lesiones traumáticas ni infiltrativas evidentes.

IMPRESIÓN:
Examen sin evidencias de tromboembolismo pulmonar. Pequeños focos de condensación bilaterales periféricos sugerentes de infartos pulmonares.